Hallazgos:
Aorta torácica de calibre y trayecto conservados en todos sus segmentos. Tronco de la arteria pulmonar de 22 mm de diámetro. Corazón de tamaño normal. Se observa dilatación de arterias bronquiales, especialmente a izquierda, donde alcanzan hasta 3 mm, una de ellas nace desde la arteria vertebral izquierda y las otras desde la aorta descendente. Dichas arterias, se dirigen al lóbulo superior izquierdo, en relación a un área de bronquiectasias cilíndricas y quísticas, que se asocia a una cavidad con un nódulo en su interior, sugerente de micetoma, ya visible en estudio previo y sin variaciones en su tamaño. Atelectasia parcial y bandas cicatriciales en LSI. Bronquiectasias cilíndricas en el lóbulo inferior izquierdo. Han aparecido múltiples nódulos centro-lobulillares y áreas de relleno alveolar en LSI, LM y ambos lóbulos inferiores. No se observan adenopatías mediastínicas. No se observa derrame pleural ni pericárdico.

Impresión diagnóstica:
Dilatación de arterias bronquiales, asociadas a un área de bronquiectasias cilíndricas y quísticas en el lóbulo superior izquierdo. Nódulos centrolobulillares y áreas de relleno alveolar bilateral, no visibles en estudio previo, que pueden estar en contexto hemorrágico o infeccioso, entre otras etiologías. Lesión nodular intracavitaria en el lóbulo superior izquierdo, sugerente de micetoma, sin variaciones. Bronquiectasias en el lóbulo inferior izquierdo, sin cambios.